Descripción de hallazgos: Tráquea y bronquios principales permeables. En el parénquima pulmonar no se observan nódulos. La densidad nodular visible en la radiografía corresponde a un nódulo mamario derecho totalmente calcificado. Superficies pleurales normales. En el mediastino los grandes vasos presentan configuración y calibre normal. Corazón de tamaño conservado. No se observan linfonodos hiliares o mediastínicos aumentados de tamaño. Nódulo tiroídeo derecho, como hallazgo incidental.
Impresión: El nódulo visible en la radiografía corresponde a un nódulo calcificado en la mama derecha. Nódulo tiroídeo derecho, como hallazgo incidental.